Tomografía computada de tórax

Hallazgos:
Vía aérea principal permeable. No se observa imagen de condensación. Clips quirúrgicos y cambios de aspecto residual en el vértice del pulmón izquierdo. Nódulo calcificado en el LID. Nódulo de 6 mm en el segmento apical del LSD. Opacidad nodular 6 mm en el segmento basal posterior del lóbulo inferior izquierdo. Pequeñas imágenes nodulares pulmonares menores de 4 mm bilaterales. Disminución de volumen del lóbulo inferior izquierdo, asociado a algunas bronquiectasias de los segmentos basales. No se observa derrame pleural ni neumotórax. Grandes vasos mediastínicos de trayecto y calibre normales. Calcificaciones parietales aórticas. Corazón de tamaño normal. No se observa linfonodos mediastínicos mayores de 10 mm. Nódulo tiroideo izquierdo posterior de 10 mm. Aplastamientos vertebrales. Colapso del cuerpo vertebral con leve impactación del cuerpo vertebral T12, el cual se proyecta hacia posterior y comprime el saco dural. Fragmentación parcial de la cabeza humeral izquierda con pérdida de definición de la superficie articular y fragmentos óseos libres. Moderada distensión capsular. Pequeña hernia hiatal por deslizamiento.

Impresión diagnóstica:
Nódulos pulmonares de naturaleza indeterminada. Bronquiectasias del lóbulo inferior izquierdo. Ateromatosis cálcica aórtica. Colapso del cuerpo vertebral L1 con impactación de vértebra T12 y compresión del saco dural. Fragmentación de la cabeza humeral izquierda que puede estar en el contexto de una osteonecrosis y menos probablemente una lesión secundaria. Podría ser útil caracterizar con Resonancia Magnética.